Tomografía computada de tórax

Descripción de hallazgos:
Árbol tráqueo-bronquial principal permeable. Grandes vasos mediastínicos de trayecto y calibre normal. Pulmones bien insuflados, con enfisema paraseptal y centrolobulillar bilateral leve, de predominio en lóbulos superiores. Opacidad plana en segmento basal posterior izquierdo de 7x6 mm. de aspecto benigno. Nódulos de 3 mm en segmento anterior de LSD y de 2 mm en segmento posterior de LSD. No se observa derrame pleural. Linfonodo de hasta 10mm pretraqueales, subcarinales e hiliar derecho, este último calcificado. Corazón de tamaño normal.

Impresión diagnóstica:
Enfisema pulmonar leve. Pequeños nódulos pulmonares de naturaleza indeterminada.